TC de tórax
Hallazgos: Àrbol traqueo bronquial principal permeable. No se observa masas pulmonares. Nódulo de 5 mm en segmento anterior de lóbulo superior derecho, no calcificado. Mínimo enfisema centrolobulillar. Bandas atelectásicas en ambas bases pulmonares. No observo adenopatías mediastínicas. Tronco supraaórticos tortuosos. Calcificaciones de la aorta descendente. Disminución relativa de la densidad del pool sanguíneo, sugerente de anemia. Mínimo derrame pleural derecho. No hay derrame pericárdico.
Impresión diagnóstica: Diminuto nódulo pulmonar de aspecto indeterminado del lóbulo superior derecho. No se demostró masas pulmonares. Atelectasias bibasales. Mínimo derrame pleural derecho. Signos de anemia.